Tomografía computada de tórax
Hallazgos: Se logra suficiente contraste a nivel de arteria pulmonar y ramas segmentarias. Defectos de llene en la rama derecha de la arteria pulmonar, ramas segmentarias de lóbulos superior e inferior derechos, y en rama para el segmento lingular. Arteria pulmonar a nivel de la bifurcación de calibre normal, con diámetro de 28 mm. Cámaras cardiacas de tamaño conservado, con discreta desviación de septo hacia la izquierda y con relación VD/VI mayor a 1. Grandes vasos mediastínicos de trayecto y calibre normal. No se observa derrame pleural. Linfonodo subcarinal prominente, mide 9 mm. Árbol tráqueo-bronquial principal permeable. Ha aparecido contenido intraluminal, puede corresponder a mucosidad. Se observa regresión parcial de las condensaciones de ambos lóbulos inferiores, las que actualmente presentan densidad predominantemente en vidrio esmerilado. Ha aparecido un foco periférico en vidrio esmerilado, con forma triangular y base pleural, en el segmento lingular lateral. Enfisema pulmonar centrolobulillar tenue. Densidades reticulares periféricas asociadas a bronquiectasias por tracción de predominio basal.
Impresión: Tromboembolismo pulmonar bilateral, con algunos signos de sobrecarga ventricular derecha. Aparición de foco en vidrio esmerilado en el segmento lingular que puede estar en contexto de infarto pulmonar. Regresión parcial de las condensaciones previamente informadas. Enfisema asociado a fibrosis pulmonar.